TC DE TÓRAX
HALLAZGOS: Tráquea y vía aérea central permeable. No hay masas pulmonares. Nódulos subpleural de 5 mm. en el segmento basal posterior del lóbulo inferior izquierdo, y un nódulo triangular adosado a la pleura de 4 mm. en el antero-medial de este mismo lóbulo. No observo una enfermedad intersticial. En el mediastino no hay evidencias de adenopatías. En ambas axilas se observa adenopatías de hasta 1.5 cm., a derecha asociadas a engrosamiento cutáneo. No hay derrames pleural ni pericárdico. No hay lesiones óseas. En cortes que incluyen el abdomen se advierte un nódulo que impresiona suprarrenal derecho con realce tras la administración de contraste, que mide 2.5 x 1.7 cm. Placas de ateroma calcificadas en arco aórtico.
IMPRESIÓN DIAGNÓSTICA: Adenopatías axilares. Nódulo suprarrenal derecho. Nódulos pulmonares de aspecto indeterminado. Ateromatosis aórtica.